TOMOGRAFÍA COMPUTADA DE TÓRAX
ANTECEDENTES: Dolor torácico. Tromboembolismo pulmonar antiguo.
DESCRIPCIÓN DE HALLAZGOS: En el territorio vascular pulmonar se observan defectos de llene lineales en arteria para el lóbulo inferior derecho y pequeño defecto de llene en arteria para segmento apicoposterior de lóbulo superior izquierdo, periférico. Estos defectos estaban presentes en estudio anterior del año 2016. Se ha resuelto un trombo que se observaba en la arteria pulmonar izquierda en estudio previo. No se han agregado imágenes de tromboembolismo pulmonar reciente. El tronco de la arteria pulmonar aumentada de calibre, mide 32 mm. Corazón con aumento de tamaño del VD. La relación ventrículo derecho - VI es mayor de 1. Aorta torácica de trayecto y calibre conservado con placas de ateroma en el cayado. No se observan adenopatías mediastínicas o hiliares. Parénquima pulmonar sin focos de condensación, Bandas parenquimatosa y leve reticulado periférico inespecífico, que se visualizaba también en el estudio previo. Pequeño nódulo pulmonar derecho de 5 mm, sin cambios (imagen 130). No se observa derrame pleural. Estructura ósea sin lesiones destructivas o infiltrativas.
IMPRESIÓN DIAGNÓSTICA: Hallazgos compatibles con tromboembolismo pulmonar crónico. Signos sugerentes de hipertensión pulmonar. Reticulado subpleural bilateral inespecífico.